Antecedentes: Cirugía de reemplazo valvular aórtico.
Hallazgos: En el territorio vascular pulmonar no se observan defectos de llene que sugieran trombos. Tronco de la arteria pulmonar de calibre normal. Prótesis valvular aórtica y reemplazo de aorta ascendente. Leve cantidad líquido periprotésico, postquirúrgico. No se observan colecciones mediastínicas. No se observa gas. Aterosclerosis aórtica y discreta irregularidad de la pared en la aorta descendente proximal. No se observan cambios inflamatorios o imágenes aneurismáticas. Corazón de tamaño normal. Linfonodos mediastínicos levemente aumentados de tamaño. Leve derrame pleural bilateral. Atelectasia de lóbulos inferiores. Signos de enfermedad intersticial y enfisema pulmonar visualizados en estudio preoperatorio. Atelectasia pulmonar adyacente a la aorta descendente. Suturas metálicas esternales sin signos de dehiscencia. Nódulo suprarrenal derecho
Impresión diagnóstica: Examen sin hallazgos sugerentes de disección aórtica o TEP. Cambios quirúrgicos en el mediastino. Leve derrame pleural bilateral. Atelectasias basales y adyacente a la aorta descendente.